Tomografía computada de tórax
Descripción de hallazgos: Traquea y bronquios principales permeables. Tubo endotraqueal con extremo aproximadamente 4 cm. de la carina. Ocupación por secreciones del lumen de los bronquios para los segmentos basales posteriores de los lóbulos inferiores. Moderado derrame pleural bilaterales asociado a atelectasia de gran parte de los lóbulos inferiores. No se observa neumotórax. Grandes vasos mediastínicos de calibre conservado, con placas de ateroma parietales aórticas. Corazón de tamaño conservado. Calcificaciones en arterias coronarias. Linfonodos mediastínicos de tamaño normal. Catéter venoso yugular derecho con extremo en vena yugular derecha y defecto de llene periférico en el mismo vvaso compatible con trombo. Catéter venoso izquierdo con extremo en vena cava superior. Sonda enteral con extremo infradiafragmático.
Impresión diagnóstica: Moderado derrame pleural bilateral asociado a atelectasia de gran parte de los lóbulos inferiores. Trombosis parcial de vena yugular interna derecha. Ateromatosis cálcica aórtica y de arterias coronarias.